Descripción de hallazgos:
Tráquea y bronquios fuentes permeables. Bronquiectasias cilíndricas en lóbulo superior izquierdo, sin cambios. Ya no se reconoce el área con atenuación en vidrio esmerilado periférica en el segmento anterior del lóbulo superior izquierdo. Ha disminuido la otra área similar más pequeña en el segmento anterior del lóbulo superior derecho. Pequeños nódulos calcificados bilaterales, benignos, sin cambios. Atelectasias pasivas bibasales. Banda atelectásica del segmento lingular inferior, sin cambios. No se reconoce derrame pleural. No se observa condensación ni neumotórax. Corazón de tamaño normal. Sin derrame pericárdico. No se observan linfonodos mediastínicos mayores de 10 mm. Ya no se aprecia el enfisema en tejido subcutáneo a nivel del arco anterior de la 7ma costilla derecha. Resto del estudio sin variaciones significativas.

Impresión:
Disminución de tamaño y extensión de las áreas en vidrio esmerilado en lóbulos superiores. Atelectasias pasivas bibasales.